TC de tórax
Hallazgos: Se logra adecuado contraste a nivel de arteria pulmonar y ramas segmentarias. Arteria pulmonar a nivel de la bifurcación de calibre normal. Cámaras cardiacas de tamaño normal, sin desviación de septo y con relación VD/VI menor a 1. Grandes vasos mediastínicos de trayecto y calibre normal. Aorta y vasos arteriales supraaórticos con placas de ateroma, algunas calcificadas. Árbol tráqueo-bronquial principal permeable. Presenta secreción mucosa que se moviliza con la tos. Pulmones bien insuflados, sin imágenes de condensación ni nódulos mayores de 4 mm. Atelectasias subsegmentarias bibasales, en lóbulo medio y en la língula. No se observa derrame pleural. No se observa linfonodos mediastínicos aumentados de tamaño. Pequeña hernia de Bochdalek a izquierda con contenido adiposo. Vía venosa central subclavia derecha con extremo distal en vena cava superior. Vía biliar intra y extrahepática aumentadas de calibre.
Impresión diagnóstica: Ateromatosis aórtica y de troncos supraaórticos. Atelectasias subsegmentarias bilaterales.